Informe de TC de tórax
Descripción de hallazgos: Tráquea y bronquios de calibre normal, permeables. Ascenso del hemidiafragma derecho, sin variación. Persiste engrosamiento intersticial periférico y peribroncovascular congestivo bilateral, sin cambios. Moderado derrame pleural derecho y escaso derrame pleural izquierdo, de menor cuantía. Diminutas calcificaciones pleurales derechas sin cambios. Atelectasia segmentaria del lóbulo inferior derecho con reexpansión parcial respecto del control previo. Se ha resuelto atelectasia en lóbulo inferior izquierdo. No se han agregado áreas de condensación. Corazón de tamaño normal. Arteria pulmonar de calibre conservado. Artefactos de flujo en arterias segmentarias distales bilaterales. Aorta de calibre y trayecto normales. No se identifican adenopatías.
Impresión: Persisten signos de congestión pulmonar. Derrame pleural bilateral, mayor a derecha, de menor cuantía. Atelectasia parcial del lóbulo inferior derecho , de menor cuantía. Resto sin variacion.